Tomografía computada de tórax

Hallazgos:
Vía aérea principal permeable, con escasas secreciones traqueales bajas. Nódulo cavitado de 13 x 9 mm en la periferia del segmento anterior del lóbulo superior derecho (imagen 163). Atelectasia parcial del lóbulo inferior derecho y subsegmentarias del lóbulo inferior izquierdo. Derrame pleural bilateral, moderado a derecha y laminar a izquierda, de densidad líquida. Corazón de tamaño normal. Leve derrame pericárdico. Grandes vasos mediastínicos permeables, de calibre normal. Catéter epicutáneo derecho con extremo distal insinuado en unión cavo-atrial. No se observan linfonodos mediastínicos aumentados de tamaño. Área hipodensa periférica de aspecto cuneiforme de 38 mm en el segmento hepático VII. Moderada cantidad líquido peritoneal, de mayor cuantía. Sonda enteral con extremo distal en fondo gástrico. Clips en el hilio hepático y en vena cava inferior. No se identifican lesiones óseas de aspecto agresivo.

Impresión:
Nódulo cavitado en lóbulo superior derecho. Dentro del diagnóstico diferencial considerar embolía séptica y nódulo necrobiótico. Moderado derrame pleural derecho y laminar izquierdo, con atelectasia pasiva parcial del lóbulo inferior derecho. Leve derrame pericárdico. Área hipodensa en la periferia del lóbulo hepático derecho parcialmente caracterizable en este estudio. Moderada ascitis.